TC de tórax
Antecedentes: Neoplasia endometrial. Control. Comparación: Tomografía computada del 18 de julio de 2018.
Descripción de hallazgos: Tráquea y bronquios permeables. No se observan focos de condensación o nódulos sospechosos. Superficies pleurales normales. Aorta torácica y arteria pulmonar de calibre conservado. Corazón de tamaño normal. Linfonodos hiliares o mediastínicos sin alteraciones. Pequeña hernia diafragmática posterior izquierda con contenido adiposo. Pequeños nódulos tiroideos. Estructura ósea sin lesiones.
Impresión diagnóstica: Examen sin hallazgos de diseminación en el tórax.